Hallazgos:
Examen técnicamente adecuado, con buena opacificación de la arteria pulmonar y sus ramas. Defectos de llene centrales en ramas subsegmentarias anteriores del lóbulo superior del lóbulo superior derecho, segmentaria basal posterior del lóbulo inferior derecho y subsegmentarias superior, basal posterior y basal lateral del lóbulo inferior derecho, compatibles con trombos. Tronco de la arteria pulmonar de 25 mm de diámetro. Cámaras cardiacas de tamaño conservado, con relación VD/VI < 1. Restantes vasos mediastínicos sin alteraciones. No se observa linfonodos mediastínicos mayores a 10 mm. Superficies pleurales y pericardio sin alteraciones. Árbol traqueo-bronquial principal permeable. Pulmones sin imágenes de condensación ni nódulos sospechosos. Esqueleto torácico sin lesiones. Espondilosis de columna dorsal multisegmentaria.

Impresión diagnóstica:
Tromboembolismo pulmonar agudo de ramas segmentaria y subsegmentarias del pulmón derecho, sin signos de sobrecarga ventricular derecha.